Informe de TC de tórax

Hallazgos:
Masa con densidad de partes blandas de 65 x 62 x 60 mm en mediastino medio, que engloba y estenosa la vena cava superior y tronco anterior de la arteria pulmonar e infiltra tráquea inferior y bronquio fuente derecho. Contacta ampliamente el arco aórtico. El lumen de la cava superior es de 2 mm en su porción más estenótica. Trombosis del tronco venoso braquiocefálico izquierdo. Adenopatías en mediastino anterior y subcarinales de hasta 14 mm de diámetro. Numerosos nódulos pulmonares intravasculares, uno de ellos en el lóbulo superior izquierdo se asocia a imágen de condensación en cuña periférica compatible con infarto pulmonar. Pequeños nódulos pulmonares de naturaleza indeterminada de 5 mm de diámetro. Enfisema pulmonar de distribución heterogénea con mayor compromiso los lóbulos superiores. Cámaras cardíacas de tamaño normal. Derrame pericárdico laminar.

Impresión:
Masa mediastínica compatible con adenopatías confluentes, con infiltración de la vía aérea y estenosis crítica de la vena cava superior. Trombosis del tronco venoso braquiocefálico izquierdo Nódulos pulmonares la mayoría intravasculares compatible con lesiones secundarias. Imagen compatible con infarto pulmonar.